INFORME DE TC DE TÓRAX

DESCRIPCIÓN DE HALLAZGOS:
Vía aérea principal permeable. Persisten sin variaciones las bronquiectasias bilaterales. Han aparecido múltiples opacidades en vidrio esmerilado periféricas y otras de disposición peribroncovascular en todos los lóbulos y un foco de condensación del segmento superior del lóbulo inferior izquierdo. Algunas imágenes quísticas pulmonares bilaterales inespecíficas, sin cambios. Atelectasia parcial de segmentos basales posteriores de los lóbulos inferiores. Leve engrosamiento septal liso en los lóbulos superiores, de aspecto congestivo. Ha aumentado el derrame pleural bilateral, siendo moderado, mayor a derecha, sin signos de organización. Se mantiene escasa cantidad de líquido en saco pericárdico. Corazón de tamaño normal. Dilatación de la aorta ascendente de hasta 40 mm, sin variaciones. El resto de los grandes vasos mediastínicos mantiene calibre conservado. Ateromatosis calcificada aortocoronaria. No han aparecido linfonodos mediastínicos ni hiliares pulmonares aumentado de tamaño. Persiste el edema del tejido adiposo subcutáneo de la pared toracoabdominal, de mayor magnitud. Esqueleto óseo torácico sin lesiones destructivas ni infiltrativas evidentes. Hernia hiatal pequeña, sin cambios.

IMPRESIÓN:
Foco de condensación en el lóbulo inferior izquierdo y múltiples opacidades en vidrio esmerilado bilaterales, posiblemente en contexto de un cuadro inflamatorio- infeccioso. Derrame pleural bilateral moderado, mayor a derecha. Resto del estudio sin cambios significativos.